TOMOGRAFÍA COMPUTADA DE TÓRAX

HALLAZGOS:
Tráquea y bronquios de calibre normal, permeables. Persisten nódulos pulmonares bilaterales, sin variación de tamaño y número, el mayor en el segmento basal anterior del lóbulo inferior derecho de 12 mm. Patrón de atenuación en mosaico difuso, sin atrapamiento aéreo, sin cambios, inespecífico. No hay evidencias de derrame pleural. Corazón de tamaño normal, con adelgazamiento de la pared apical del VI, de aspecto secuelar isquémico. Arteria pulmonar en de calibre normal. Aorta de calibre normal. Persiste estenosis crítica en la AC común izquierda, con contenido hipodenso ocupando el lumen, sin cambios. No se han agregado adenopatías en mediastino. No se han agregado lesiones óseas destructivas.

IMPRESIÓN:
Nódulos pulmonares bilaterales, estables. Estenosis crítica de arteria carótida común izquierda, sin variación.